TC DE TÓRAX

HALLAZGOS:
Estudio limitado debido a artefactos de movimiento. Árbol traqueo-bronquial principal permeable. Pulmones adecuadamente insuflados, sin nódulos sospechosos evidentes. Pequeñas condensaciones-atelectasias subsegmentarias en porciones declives de ambos lóbulos pulmonares inferiores. Quiste pulmonar aéreo de 8 mm en el segmento apicoposterior de lóbulo superior izquierdo. No se identifica derrame pleural ni neumotórax. Corazón de tamaño normal. Calcificación parietal de las coronarias y del plano valvular aórtico. No se identifica derrame pericárdico. Grandes vasos mediastínicos de trayecto y calibre normales. No se observan linfonodos mediastínicos ni axilares aumentados de tamaño. Esqueleto torácico sin lesiones infiltrativas ni traumáticas evidentes.

IMPRESIÓN DIAGNÓSTICA:
Pequeñas condensaciones-atelectasias en porciones declives de ambos lóbulos inferiores, probablemente secundarias al decúbito. Ateromatosis coronaria.